Tomografía computada de tórax

Hallazgos:
Árbol tráqueo-bronquial principal permeable. Grandes vasos mediastínicos de trayecto y calibre normal. Pulmones bien insuflados, sin sombras de condensación. Pequeños nódulos pulmonares calcificados. No se observa derrame pleural. No se observa linfonodos mediastínicos aumentados de tamaño. Corazón de tamaño normal. Nodulos hipodensos tiroideos, el mayor de 19 mm a nivel del istmo

Impresión:
Nódulos pulmonares calcificados de naturaleza benigna. Bocio multinodular.